Informe de TC de tórax

Descripción de hallazgos:
Extenso hidroneumotórax tabicado a derecha. Condensación y colapso global del pulmón derecho. Discreta desviación mediastínica a izquierda Ocupación del lumen del bronquio lobar superior derecho e intermedio por secreciones. Prótesis esofágica con su extremo proximal fuera del lumen esofágico, aparentemente en cavidad pleural derecha. Derrame pleural izquierdo de leve a moderada cuantía, con fenómenos de atelectasia pasiva en el lóbulo inferior izquierdo. Catéter de quimioterapia con su extremo distal en vena cava superior Corazon de tamaño nomal. No se observa derrame pericárdico.

Impresión:
Hidroneumotórax derecho tabicado. Probable migración de prótesis esofágica y fístula esofago pleural. Tapon mucoso de bronquio lobar superior derecho e intermedio.